Descripción de hallazgos:
Árbol traqueo bronquial principal permeable. Opacidad pulmonar en banda, con calcificaciones, de aspecto cicatricial en el lóbulo superior derecho. No observo derrame pleural. No observo derrame pericárdico. No hay adenopatías en el mediastino. Aorta torácica de calibre normal, con algunas calcificaciones parietales. Arteria pulmonar de calibre normal. Corazón de tamaño normal. No hay alteraciones pericárdicas.

Impresión:
Sin evidencias de extensión intratorácica de su enfermedad de base. Pequeña opacidad de aspecto cicatricial en el lóbulo superior derecho.